Tomografía computada de tórax

Descripción de hallazgos:
Adecuado contraste de la arteria pulmonar. Dilatación y defectos de llenado que comprometen la arteria pulmonar derecha previo a la división lobar, con extensión a ramas lobares, segmentarias y subsegmentaias y en la arteria para el lóbulo inferior izquierdo, compatibles con trombos. Tronco de la arteria pulmonar de calibre normal. Corazón de tamaño conservado, con adecuada relación entre sus cámaras. Aorta torácica permeable y de calibre normal. No se observaron adenopatías mediastínicas. Hernia hiatal por deslizamiento. Derrame pleural laminar derecho. Vía aérea principal permeable. Divertículo traqueal posterolateral superior derecho. Focos de condensación de densidad heterogénea, con área de vidrio esmerilado, periféricos, de base pleural, que comprometen el segmento posterior del lóbulo superior derecho y otros pequeños similares en língula y lóbulos inferiores. Bandas atelectásicas bibasales. Sin lesiones óseas de carácter agresivo.

Impresión:
Tromboembolismo pulmonar de aspecto agudo central, con compromiso de rama principal derecha y de rama lobar inferior izquierda, sin signos tomográficos de sobrecarga ventricular derecha. Focos de condensación bilaterales periféricos compatibles con infarto - hemorragia pulmonar, el mayor en el segmento posterior del lóbulo superior derecho. Derrame pleural laminar derecho. Pequeña hernia hiatal.